Tomografía computada de tórax

Hallazgos:
Tráquea y bronquios permeables, de calibre normal. Enfisema pulmonar centrolobulillar mayor en los lóbulos superiores. No se observan focos de condensación ni nódulos pulmonares sospechosos. Granuloma calcificado en el lóbulo superior derecho y en el LII. Derrame pleural bilateral mayor a izquierda. Atelectasia pasiva en el lóbulo inferior izquierdo asociado a derrame. Ateroesclerosis aórtica y de arterias coronarias. Corazón de tamaño límite normal superior. Pericardio sin alteraciones. Linfonodos hiliares y mediastínicos normales.

Impresión diagnóstica:
Enfisema pulmonar leve a moderado. Derrame pleural bilateral mayor a izquierda. Ateroesclerosis aórtica y de arterias coronarias.